Hallazgos: Examen limitado por artefacto de movimiento respiratorio. Árbol traqueo-bronquial principal permeable. Tenues opacidades centrolobulillares en lóbulos superiores, que puede reflejar fenómenos inflamatorios de la vía aérea pequeña. Pulmones poco insuflados, sin imágenes de condensación ni nódulos sospechosos. Nódulo sólido de 3 mm adyacente a la cisura menor, con aspecto de linfonodo intrapulmonar. Atelectasias subsegmentarias del lóbulo medio e inferior derecho. Superficies pleurales y pericardio sin alteraciones. Corazón de tamaño normal. Grandes vasos mediastínicos de trayecto y calibre normales. No se observan linfonodos mediastínicos aumentados de tamaño. Esqueleto torácico sin lesiones traumáticas ni infiltrativas evidentes. Catéter venoso yugular derecho, con extremo distal en vena cava superior.
Impresión diagnóstica: Atelectasias subsegmentarias del lóbulo inferior izquierdo. Tenues opacidades, posiblemente en contexto inflamatorio de la vía aérea pequeña.